INFORME DE TC DE TÓRAX

HALLAZGOS:
Examen técnicamente adecuado, con buena opacificación de la arteria pulmonar y sus ramas. No se observan defectos de llene en el árbol arterial pulmonar compatibles con trombos. Tronco de la arteria pulmonar de 28 mm de diámetro. Corazón de tamaño conservado, con relación VD-VI menor a 1. Hipertrofia ventricular izquierda, sin cambios. Grandes vasos mediastínicos de trayecto y calibre normales, con algunas placas de ateroma parcialmente calcificadas, sin flaps que sugieran disección. Pequeña saliente de perfil sacular de 5 mm en aspecto lateral izquierdo del arco aórtico, sin variación respecto a examen previo. Enfisema centrolobulillar y paraseptal bilateral. Árbol traqueo-bronquial principal permeable. Pequeños nódulos pulmonares periféricos menores de 4 mm bilaterales, sin cambios. Persiste alteración del parénquima pulmonar en mosaico, con algunas zonas de menor densidad vascular. No se observan linfonodos mediastínicos aumentados de tamaño Banda cicatricial anterior superior derecha.

IMPRESIÓN:
Examen sin evidencias de disección aórtica. Pequeña dilatación sacular del arco aórtico, inespecífica, sin cambios. Ateromatosis cálcica aórtica y de de vasos supraaórticos. Enfisema pulmonar centrolobulillar y paraseptal.